Informe de TC de tórax
Hallazgos: Vía aérea principal permeable. No se observa focos de condensación ni nódulos sospechosos. Superficies pleurales y pericardio sin alteraciones. Corazón de tamaño normal. Grandes vasos mediastínicos de trayecto y calibre normales. El tronco de la arteria pulmonar mide 23 mm de diámetro. Moderada ateromatosis cálcica aortocoronaria. No se observan adenopatías mediastínicas. Adenopatía supraclavicular izquierda de 12 mm. Esqueleto torácico sin lesiones traumáticas ni infiltrativas evidentes. Hallazgos: Adenopatía supraclavicular izquierda. Ateromatosis cálcica aorto-coronaria.